Informe de TC de tórax
Descripción de hallazgos: Vía aérea principal permeable. Leve engrosamiento bronquial. No se observa focos de condensación. Pequeños nódulos sólidos de hasta 3 mm en el lóbulo superior derecho, inespecíficos. No se observa nódulos sospechosos. Finas bandas atelectásicas bibasales, que mejoran significativamente en adquisición en prono. Tenues opacidades micronodulares en vidrio esmerilado peribroncovasculares en el segmento anterior del lóbulo superior derecho. No se observa derrame pleural. Grandes vasos mediastínicos de calibre normal. Placas de ateroma calcificadas parietales aórticas. Corazón de tamaño normal. Calcificaciones en arterias coronarias. No se observa derrame pericárdico. Algunos linfonodos mediastínicos, no mayores de 10 mm. Hernia hiatal, con ascenso de fondo gástrico al tórax. No se observa lesiones óseas destructivas. Espondilosis e hipercifosis dorsal multisegmentaria. Disminución difusa de la densidad hepática. Algunos divertículos en las porciones visibles del colon, sin signos de complicación. Pequeñas imágenes hipodensas en el bazo de hasta 7 mm, que pueden corresponder a quistes.
Impresión diagnóstica: Tenue vidrio esmerilado del lóbulo superior derecho, de aspecto inflamatorio. Ateromatosis aortocoronaria. Hernia hiatal. Esteatosis hepática difusa. Diverticulosis de colon.